HALLAZGOS: Examen técnicamente adecuado, con buena opacificación de la arteria pulmonar y sus ramas. No se observa defectos de llene en el árbol arterial pulmonar compatibles con trombos. Tronco de la arteria pulmonar de calibre normal, mide 28 mm de diámetro. Ventrículo derecho de tamaño levemente aumentado respecto a ventrículo izquierdo. Septo interventricular sin alteraciones. Ateromatosis de vasos coronarios. Placas cálcicas en cayado, aorta descendente y subclavia derecha. Hernia hiatal por deslizamiento, con fondo gástrico ascendido al tórax. Árbol traqueo-bronquial principal permeable. No se observa imágenes de condensación ni nódulos sospechos. Patrón reticular subpleural bilateral asociado a bronquiectasias y bronquiolectasias por tracción, sin gradiente craneocaudal, con leve mayor compromiso en lóbulo medio y língula, no se observa panalización. Superficies pleurales y pericardio sin alteraciones. No se observan linfonodos mediastínicos aumentados de tamaño. Esqueleto torácico sin lesiones traumáticas ni infiltrativas evidentes. Cambios degenerativos de columna dorsal.
IMPRESIÓN: Examen sin evidencias de tromboembolismo pulmonar. Enfermedad pulmonar intersticial difusa fibrosante, con patrón de posible UIP. Ateromatosis aorto-coronaria y de vasos supraaórticos. Leve dilatación ventricular derecha. Hernia hiatal.